Informe de TC de tórax

Hallazgos:
Examen técnicamente adecuado, con buena opacificación de la arteria pulmonar y sus ramas. Se observa trombo de aspecto agudo en las ramas para el segmento basal posterior y basal lateral del LID, parcialmente oclusivos. El tronco de la arteria pulmonar mide 25 mm de diámetro. Cámaras cardíacas de tamaño conservado con una relación VD/VI menor a uno. Grandes vasos mediastínicos de calibre y trayecto conservados. Placas ateromatosas calcificadas de pared aórtica y vasos supraaórticos. Adenopatía en el espacio retroesofágico a nivel de la bifurcación del tronco de la arteria pulmonar de 12 mm. En la región cervical baja izquierda se observa un conglomerado de adenopatías con centro hipodenso de hasta 25 x 16 mm. Superficies pleurales y pericardio sin alteraciones. Árbol tráqueo-bronquial principal permeable. Focos de ocupación del espacio aéreo bibasales de morfología triangular asociados a atelectasias subsegmentarias bilaterales. Nódulo sólido de 4 mm en el segmento lateral del LM y nódulo sólido de 7 mm en el segmento antero-lateral del LII. Nódulo calcificado de 4 mm en el segmento lingular inferior, benigno. Lesión focal osteolítica, expansiva, de 24 mm en el aspecto inferior del esternón, de 8 mm en el aspecto inferior de escápula derecha y del arco anterior de la 2° costilla derecha que mide 12 mm, de 9 mm en el cuerpo vertebral de T5 y de 13 mm en el cuerpo vertebral de T10.todas de aspecto agresivo. Rasgo de fractura cabalgada del arco posterior de la 9° costilla izquierda Tiroides de aspecto heterogéneo y multinodular.

Impresión diagnóstica:
Tromboembolismo pulmonar agudo segmentario basal derecho, sin signos de sobrecarga ventricular. Focos de ocupación del espacio aéreo bibasales que pudieran estar en contexto de pequeños infartos pulmonares. Lesiones osteolíticas de aspecto agresivo en los sitios descritos del esqueleto torácico. Nódulos pulmonares de naturaleza indeterminada. Conglomerado de adenopatías cervicales izquierdas y adenopatía retroesofágica.